TC de tórax
Descripción de hallazgos: Árbol traqueo-bronquial principal permeable. Trazas de enfisema centrolobulillar. Persisten el foco de condensación periférico del segmento basal lateral del lóbulo inferior derecho, que no ha variado significativamente de tamaño ni morfología. Los nódulos subpleurales de los segmento basal lateral y medial derechos de entre 7 a 11 mm, de los segmentos basales posterior y anterolateral izquierdo de entre 9 a 11 mm y uno en la língula de 8 mm, no han variado significativamente. Se ha hecho evidente un nódulo basal izquierdo adosado a la cisura de 10 mm. (Imagen 207), que era visible en estudio previo pero con artefacto de movimiento. Los restantes pequeños nódulos bilaterales, muchos de ellos de centro radiolúcido y sólo algunos cavitados, en este control muestran similar tamaño y muchos de ellos muestran franca cavitación. No han aparecido nuevos nódulos pulmonares mayores de 5 mm. Superficies pleurales y pericardio sin alteraciones. Corazón de tamaño normal. Reservorio de quimioterapia derecho con extremo del catéter en vena cava superior. Grandes vasos mediastínicos de calibre y trayecto conservado. Calcificaciones parietales en arco y aorta descendente. No se observan adenopatías mediastínicas. Nódulo tiroideo derecho con calcificaciones, sin cambios. Respecto al estudio previo, ha aparecido una lesión esclerótica en el cuerpo del esternón. Esclerosis del cuerpo vertebral T4, sin variaciones. Pectus excavatum.
Impresión: Estabilidad del tamaño de la condensación basal derecha y de los nódulos pulmonares subpleurales. Persisten los otros numerosos pequeños nódulos pulmonares ya conocido, que en este control muestran mayor cavitación.. Ha aparecido una lesión esclerótica en cuerpo del manubrio esternal, de aspecto sospechoso. Resto del estudio sin cambios.